TC de tórax

Descripción de hallazgos:
Vía aérea central permeable. Extensas opacidades en vidrio esmerilado, de distribución de predominio periférico y en menor medida peribroncovascular, algunos con engrosamiento septal dando aspecto de empedrado, que comprometen todos los segmentos pulmonares. Se asocian a focos de condensación periféricos en lóbulos inferiores y língula. Leve enfisema paraseptal. No observo nódulos sospechosos evidentes en parénquima evaluable. Superficies pleurales y pericardio sin alteraciones. Corazón de tamaño normal. Calcificaciones coronarias. Grandes vasos mediastínicos de calibre normal. Vasos supraaórticos elongados. Placas cálcicas parietales en arco y aorta descendente. No se observa adenopatías mediastínicas. No se observa lesiones óseas de asepcto agresivo. Cambios degenerativos, más marcado en columna cervical baja. Disminución de la densidad hepática en forma difusa.

Impresión:
Hallazgos pulmonares altamente sugerentes de neumonía por COVID-19. Leve enfisema pulmonar. Ateromatosis aortocoronaria. Esteatosis hepática difusa.